INFORME DE TC DE TÓRAX
DESCRIPCIÓN DE HALLAZGOS: Tubo de traqueostomía a 3.5 cm. de la carina. Grandes vasos mediastínicos de calibre y trayecto conservado. Perisite condensación que compromete todo el lóbulo inferior derecho, actualmente con focos hipodensos en su espesor que sugieren necrosis. Actualmente se observa derrame pleural derecho de moderada cuantía no observado en examen anterior, sin signos de tabicación evidente. La condensación basal izquierda ha aumentado en extensión levemente. Se han agregado otros pequeños focos de condensación periféricos anteriores en los lóbulos superiores, escasos. Además existen pequeños nódulos pulmonares de hasta 5 mm. en segmento lateral del lóbulo medio y segmento superior del lóbulo inferior izquierdo. No se observan linfonodos mediastínicos mayores de 10 mm. Corazón de tamaño conservado. Pericardio sin alteraciones. Ventana ósea sin lesiones.
IMPRESIÓN DIAGNÓSTICA: Neumonía multifocal de leve mayor extensión que en estudio previo. Signos de necrosis en foco del LID. Derrame pleural moderado derecho. Nódulos pulmonares de aspecto indeterminado, sin cambios.